Hallazgos:
Vía aérea central permeable. Lobectomía inferior izquierda. No se observa alteración a nivel del muñón. No se observan nódulos pulmonares sospechosos. El pequeño nódulo lingular de 2 mm no presenta cambios. No se identifica linfonodos mediastínicos ni axilares aumentados de tamaño. Remanente tímico mediastino anterior. Esqueleto torácico sin lesiones de aspecto destructivo ni infiltrativo evidentes. Resto del estudio sin nuevos hallazgos.

Impresión:
Control CA pulmonar operado, sin signos de recidiva.